TOMOGRAFÍA COMPUTADA DE TÓRAX
HALLAZGOS: Árbol tráqueo-bronquial principal permeable. Grandes vasos mediastínicos de trayecto y calibre normal. Área de opacidad en vidrio esmerilado en la periferia del segmento anterior del lóbulo superior derecho de aspecto inespecífico. Extenso derrame pleural izquierdo y moderado a derecha, aparentemente libre por su disposición. Áreas de engrosamiento pleural bilateral. Adenopatía paracardiaca derecha de 11 mm. Corazón de tamaño normal. Ateromatosis mixta aórtica y de ramas principales. Imagen hipodensa en el lóbulo tiroideo derecho de 4 mm, de aspecto quístico, que puede ser mejor caracterizada con ecotomografia.
IMPRESIÓN: Derrame pleural bilateral mayor a izquierda. No es posible determinar la presencia de tabiques con este método. Ateromatosis aórtica.